TC de tórax

Hallazgos:
Examen técnicamente adecuado, con buena opacificación de la arteria pulmonar y sus ramas. No se observan defectos de llene en el árbol arterial pulmonar compatibles con trombos. Tronco de la arteria pulmonar de 31 mm de diámetro. Cámaras cardiacas de tamaño conservado, con relación VD/VI < 1. Grandes vasos mediastínicos sin alteraciones. Adenopatia mediastinica en el espacio pre-vascular y periesofágicas de hasta 13 mm. Superficies pleurales y pericardio sin alteraciones. Árbol traqueo-bronquial principal permeable. No se observan imágenes de condensación. Nódulo solido en el segmento anterior del LSD de 2 mm (Imagen 137). Se identifican otros dos nodulos en el segmento lateral del LM de 3 y 4 mm (Imagenes 203 y 207) Nódulo subpleural de 4 mm en el segmento basal posterior del LID (Imagen 215). Pequeña hernia diafragmática posterolateral izquerda de contenido adiposo. Esqueleto torácico sin lesiones traumáticas ni infiltrativas evidentes.

Impresión:
Examen sin evidencias de tromboembolismo pulmonar. Aumento de calibre del tronco de la arteria pulmonar. Nodulos pulmonares derechos de naturaleza indeterminada. Adenopatias mediastinicas, inespecificas.